Hallazgos:
Adecuada opacificación de la arteria pulmonar y sus ramas. Artefacto de respiración del paciente No se observan defectos de llene en el árbol arterial pulmonar compatibles con trombos. Tronco de la arteria pulmonar de 28 mm de diámetro. Cámaras cardiacas de aumentadas de tamaño, con relación VD/VI < 1. Aorta torácica en sus segmentos ascendente y descendente de tamaño limite alto, miden 40 y 35 mm respectivamente, con placas calcificadas parietales. Calcificaciones de las arterias coronarias. No se observan linfonodos mediastínicos mayores de 10 mm. Leve derrame pericárdico. Árbol traqueo-bronquial principal permeable. Pulmones poco insuflados, con derrame pleural bilateral mayor a izquierda e intercisural, con atelectasias pasivas bibasales. No se observan imágenes de condensación ni nódulos mayores de 3 mm. Opacidades en vidrio esmerilado de predominio en porciones declive de los segmentos posteriores, como signo de congestión pulmonar. Esqueleto torácico sin lesiones traumáticas ni infiltrativas evidentes.

Impresión:
Examen sin evidencias de tromboembolismo pulmonar. Signos de congestión pulmonar. Cardiomegalia Leve derrame pericárdico. Ateromatosis aórtica y de vasos coronarios. Aorta ascendente y descendente de tamaño limite alto. Derrame pleural bilateral, leve a derecha y moderado a izquierda.